Tomografía computada de tórax
Hallazgos: Árbol traqueo-bronquial principal permeable. Pequeña condensación perihiliar en la língula, no presente en examen previo. Las adenopatías mediastínicas e hiliares izquierdas han aumentado en número y tamaño al comparar con examen previo. Estas son homogéneas, de baja densidad, de límites parcialmente definidos y se asocian a moderado aumento de densidad y grosor del tejido adiposo mediastínico adyacente de aspecto inflamatorio. Se observan también algunos linfonodos cervicales anteriores aumentados de tamaño. Leve derrame pleural izquierdo y laminar a derecha, asociado a atelectasias subsegmentarias basales posteriores, no visualizado en examen previo. Corazón de tamaño normal. Leve cantidad de líquido pericárdico en el receso aórtico superior. Grandes vasos mediastínicos sin alteraciones. Esqueleto torácico sin lesiones.
Impresión: Adenopatías mediastínicas e hiliares izquierdas, de mayor tamaño que en examen previo asociado a cambios inflamatorios en el mediastino. Pequeño foco de condensación central en la língula. Leve derrame pleural bilateral mayor a izquierda.